Tomografía computada de tórax
Hallazgos: Árbol tráqueo-bronquial principal permeable. Grandes vasos mediastínicos de trayecto y calibre normal. Atelectasias subsegmentarias en lóbulo medio y lóbulo inferior izquierdo y pequeño foco de condensación periférico de base pleural. Nodulo de 4 mm en el segmento basal anteromedial del lobulo inferior izquierdo. Escaso neumotórax derecho antero superior loculado, comunicado con pequeño bronquio subsegmentario apical del lobulo superior derecho. No se observa derrame pleural. No se observa linfonodos mediastínicos aumentados de tamaño. Corazón de tamaño normal. Quistes tiroídeos en lóbulo derecho no captantes del medio de contraste. Espondilosis dorsoIumbar. Esófago no visualizable.
Impresión: Fistula broncopleural con pequeño neumotórax loculado anterosuperior derecho. Pequeño nódulo pulmonor de naturaleza indeterminada. Quistes tiroideos